HALLAZGOS: Árbol traqueobronquial principal permeable. No se identifican focos de condensación ni nódulos pulmonares de aspecto sospechoso. Leve enfisema paraseptal y trazas de enfisema centrolobulillar. Nódulo pulmonar sólido de 10 mm en el segmento anteromedial del lóbulo inferior izquierdo (imagen 189). Superficies pleurales y pericardio sin alteraciones. Corazón de tamaño normal. Grandes vasos mediastínicos de trayecto de calibre normal. Ateromatosis aórtica y coronaria. Adenopatía paratraqueal inferior izquierda de 2 mm. No se observan lesiones óseas de aspecto agresivo. Hernia hiatal con ascenso del fondo gástrico. Osteocondrosis y osteoporisis multisegmentaria, con fractura antigua por acuñamiento en T7.
IMPRESIÓN: Nódulo pulmonar sólido de aspecto sospechoso en el lóbulo inferior izquierdo. Se sugiere control. Adenopatía paratraqueal inferior izquierda. Enfisema pulmonar paraseptal y centrolobulillar. Ateromatosis aórtica y coronaria. Hernia hiatal. Fractura osteoporótica aspecto antiguo en T7.